TC de tórax

Descripción de hallazgos:
Artefacto de movimiento respiratorio. Cambios postquirúrgicos de lobectomía inferior derecha, con leve engrosamiento pleural basal ipsilateral, sin cambios. Árbol traqueo bronquial principal permeable, con imágenes de impactación mucosa multisegmentaria, mayor a derecha. El foco en vidrio esmerilado de 11mm del segmento medial del lóbulo medio que se controla se ha resuelto, así como la opacidad nodular subpleural en vidrio esmerilado de 9 mm que había aparecido en control previo. También se han resuelto los nódulos centrolobulillares de configuración de "árbol en brote" en el segmento basal anteromedial del lóbulo inferior izquierdo. Persisten sin variación significativa el tenue foco de relleno asociado a micronódulos en "árbol en brote" del segmento lateral del lóbulo medio (imagen 183) así como la opacidad peribroncovascular del segmento posterior del lóbulo superior derecho (imagen 132). Los dos pequeños nódulos en vidrio esmerilado de 4 mm en el segmento basal anteromedial (imagen 187) y basal lateral (imagen 178) del lóbulo inferior izquierdo, no muestran cambios. Ha aparecido un tenue foco de opacidad en vidrio esmerilado en el segmento apicoposterior del lóbulo superior izquierdo de 19 mm (imagen 74), asociado a escasos micronódulos centrolobulillares, posiblemente inflamatorio. Grandes vasos mediastínicos de trayecto y calibre normales. Calcificaciones en vasos coronarios. Algunos linfonodos mediastínicos parcialmente calcificados, con uno prevascular de mayor tamaño de 11 mm, sin cambios. No se observa otros linfonodos aumentados de tamaño. Tenue imagen esclerótica en el aspecto lateral de la 7ma costilla derecha, sin variaciones. Cambios degenerativos de la columna dorsal.

Impresión diagnóstica:
Regresión de las opacidades nodulares en vidrio esmerilado del lóbulo medio que se controlan. Comportamiento variable de los pequeños focos de relleno asociados a micronódulos tipo árbol en brote descritos en estudios previos, de posible origen inflamatorio, observando resolución, persistencia y aparición de ellos. Pequeños nódulos pulmonares en vidrio esmerilado izquierdos y opacidad focal del segmento posterior del lóbulo superior derecho, sin cambios. Ateromatosis coronaria.